TC DE TÓRAX

DESCRIPCIÓN DE HALLAZGOS:
Árbol traqueo-bronquial principal permeable. Imagen de partes blandas que rodea a los bronquios segmentarios apical y basal posterior del LID, se mantiene sin cambios. Pulmones adecuadamente insuflados, no se observa imágenes de condensación. Múltiples nódulos pulmonares bilaterales, dentro de los que destacan; nódulo pulmonar de 21 mm en segmento superior del LID (imagen 140). Nódulo de 5 mm en segmento lingular. Nódulos de 6 mm en segmento posterior del LSD (imagen 108 y 26). Los nódulos descritos permanecen de similar tamaño con respecto a estudio previo, no observo nódulos nuevos. Corazón de tamaño normal. Grandes vasos mediastínicos de trayecto y calibre normales. Ateromatosis aortica parietal y coronaria. Vía venosa en vena cava superior. No se observan linfonodos mediastínicos aumentados de tamaño. Esqueleto torácico sin lesiones traumáticas ni infiltrativas evidentes.

IMPRESIÓN DIAGNÓSTICA:
Implantes pulmonares sin variación significativa respecto a estudio previo. Ateromatosis aortocoronaria.